TOMOGRAFÍA COMPUTADA DE TÓRAX

HALLAZGOS:
Árbol tráqueo bronquial principal permeable. No se observan imágenes de condensación ni nódulos mayores a 4 mm. Atelectasia subsegmentaria en segmento anterior del lóbulo superior derecho. Superficies pleurales y pericardio sin alteraciones. Corazón de tamaño normal. Grandes vasos mediastínicos de calibre y trayecto normal. No se observan linfonodos mediastínicos aumentados de tamaño. Esqueleto torácico sin lesiones óseas ni destructivas.

IMPRESIÓN DIAGNÓSTICA:
Examen sin hallazgos significativos.